Informe de TC de tórax
Hallazgos: Traquea permeable, de diámetro y trayecto conservados. Bronquios principales y segmentarios permeables Grandes vasos mediastínicos de trayecto normal. Pulmones bien insuflados. Engrosamiento difuso de los septos interlobulillares asociado a algunos nodulos centrilobulillares e imágenes nodulares en vidrio bilaterales. Quiste pulmonar subpleural en el segmento basal posterior del lóbulo inferior izquierdo de 15mm de diámetro mayor y subpleural del lobulo superior derecho de 6 mm, ambos de paredes bien definidas. Atelectasias subsegmentarias basales izquierdas. Derrame pleural bilateral. Calcificaciones parietales aórticas y de arterias coronarias. Crecimiento ventricular izquierdo. No se observan linfonodos aumentados de tamaño
Impresión: Cardiomegalia. Signos tomográficos de edema pulmonar. Derrame pleural. Ateromatosis cálcica de la aorta torácica y arterias coronarias.